DESCRIPCIÓN DE HALLAZGOS: Árbol traqueo bronquial principal permeable. No se observan focos de condensación. Nódulo de 4 mm en segmento anterior del lóbulo superior derecho. Nódulo de 3 mm en el segmento lateral del lóbulo medio. No se observa derrame pleural ni neumotórax. No se observan linfonodos mediastínicos aumentados de tamaño. Corazón de tamaño normal. La aorta ascendente mide 41 mm y la descendente 28 mm. El tronco de la arteria pulmonar principal mide 27 mm. Se observa ateromatosis cálcica de aorta torácica y de tronco braquiocefálico, subclavia izquierda y arterias coronarias. Incidentalmente, se observa vesícula con cálculo de 13 mm, parcialmente calcificado en su interior. Tiroides de aspecto heterogéneo, nodular.
IMPRESIÓN: Nódulos pulmonares derechos de aspecto radiológico indeterminado. Ateromatosis cálcica de aorta torácica y de arterias coronarias. Dilatación leve de aorta ascendente. Colelitiasis. Posible nódulos tiroideos.